Hallazgos: Tráquea y bronquios de calibre normal, permeables. Leve engrosamiento intersticial periférico en el lóbulo superior derecho y, en menor medida, en el lóbulo medio, asociado a tenue vidrio esmerilado, posiblemente cambios postratamiento. No se han agregado lesiones nodulares pulmonares ni áreas de condensación. No hay evidencias de derrame pleural. Corazón de tamaño normal. Arteria pulmonar de calibre conservado. Aorta de calibre y trayecto normales. No se han agregado adenopatías en mediastino ni axilares. Prótesis mamaria bilateral. No se han agregado lesiones óseas destructivas.
Impresión diagnóstica: Examen sin evidencia de diseminación al tórax por su enfermedad base.